Tomografía computada de tórax

Hallazgos:
Vía aérea central permeable. Grandes vasos mediastínicos de calibre y trayecto conservados. Ateromatosis cálcica del cayado aórtico y de la aorta descendente. No se observa linfonodos mediastínicos aumentados de tamaño. Leve neumo-mediastino. Neumotórax derecho laminar con tubo de pleurostomía ingresando a nivel del tercio superior del hemitórax derecho. Pequeñas imágenes de enfisema paraseptal o quistes subpleurales en el segmento apical de ambos lóbulos supierores y en el segmento superior del lóbulo inferior derecho. No se observa nódulos pulmonares. Bandas atelectásicas en ambos lóbulos inferiores. No se observa derrame pleural. Importante enfisema de partes blandas a nivel de la pared torácica derecha. Corazón de tamaño normal.

Impresión diagnóstica:
Leve neumotórax derecho con tubo de pleurostomía. Moderado enfisema de partes blandas de la pared torácica derecha y leve neumo-mediastino. Ateromatosis cálcica aórtica. Bandas atelectásicas bibasales.